TC de tórax

Antecedentes clínicos:
Obs tromboembolismo pulmonar.

Hallazgos:
En el territorio vascular pulmonar no se observan defectos de llene que sugieran trombos. El tronco de la arteria pulmonar es de calibre normal, mide 22 mm. Corazón de tamaño normal. La relación VD - VI es menor de 1. Aorta torácica de trayecto y calibre conservado. Tráquea y bronquios permeables. No se observan focos de condensación o nódulos mayores de 3 mm. No se observa derrame pleural. Linfonodos hiliares y mediastínicos de tamaño normales. Estructura ósea sin lesiones.

Impresión diagnóstica:
Examen sin hallazgos sugerentes de tromboembolismo pulmonar.